Descripción de hallazgos:
Árbol traqueo-bronquial principal permeable. Leve engrosamiento bronquial e impactación mucosa de la vía aérea. Tenues opacidades parcheadas en vidrio esmerilado en el lóbulo inferior izquierdo. No se observan focos de condensación. Leve enfisema paraseptal visible en las regiones superiores de ambos pulmones. Tenue patrón en mosaico en las regiones inferiores que sugiere cambios obstructivos de la vía aérea distal. Superficie pleural y pericardio sin alteraciones. Corazón de tamaño normal. Grandes vasos mediastínicos de calibre y trayecto conservados. El timo es prominente. No se observan linfonodos mediastínicos aumentados de tamaño. Esqueleto torácico sin lesiones traumáticas ni infiltrativas.

Impresión:
Signos inflamatorios bronquiales. Leve enfisema pulmonar paraseptal. Tenues opacidades en vidrio esmerilado en el LII, de carácter inespecífico.